TC de tórax

Antecedentes. Control de cáncer endometrial, metástasis a pulmón. No se dispone exámenes previos. Hemos. Tráquea y bronquios fuentes permeables. Bandas parenquimatosas de aspecto cicatricial apicales y posteriores en el lóbulo superior derecho. No se observa focos de condensación, tampoco nódulos pulmonares. Superficie pleural lisa, sin derrame. Leve dilatación de la aorta ascendente, mide 41 mm. Calcificaciones parietales aórticas. El tronco arteria pulmonar mide 33 mm. Corazón de tamaño normal, no se observa derrame pericárdico. Calcificaciones coronarias. Pequeña hernia hiatal por deslizamiento. No se identificaron adenopatías. Sin lesiones óseas de carácter infiltrativo. Reservorio de quimioterapia con extremo de catéter en vena cava superior.

Impresión diagnóstica:
Sin evidencia de diseminación torácica. Dilatación de la arteria pulmonar, que puede estar en contexto de hipertensión pulmonar. Leve dilatación de aorta ascendente. Ateromatosis aortocoronaria. Hernia hiatal.